HALLAZGOS:
Derrame pleural derecho moderado, de menor cuantía que en TC previo. Respecto a examen previo, se ha expandido gran parte del lóbulo superior derecho, persistiendo atelectasia de los lóbulos medio e inferior con masa central hipodensa relacionada a la obliteración bronquial. Adecuada insuflación del pulmón izquierdo, sin imágenes de condensación. Se ha hecho evidente un destacado engrosamiento peribroncovascular por masa de partes blandas que rodea los bronquios centrales y se extiende al mediastino. Se asocia a engrosamiento de septos interlobulillares en el lóbulo superior derecho compatible con linfangitis carcinomatosa. Al menos tres nódulos de hasta 12 mm en el lóbulo superior derecho. Engrosamiento pleural derecho nodular, adenopatías hiliar izquierda y mediastínicas. Nódulo de 4 mm en el vértice del pulmón izquierdo Corazón de tamaño normal. Leve derrame pericárdico sin cambios Lesiones focales osteoblasticas en el cuerpo vertebral L1 y cuerpo del esternón. Lesiones focales hepáticas nodulares.

IMPRESIÓN DIAGNÓSTICA:
Masa de aspecto neoplásico en el pulmón derecho con signos de invasión hiliar, mediastínica y signos de linfangitis carcinomatosa derecha. Enfermedad metastásica sin variaciones. Atelectasia del lóbulo medio e inferior derechos. Leve derrame pericárdico.